TOMOGRAFÍA COMPUTADA DE TÓRAX
HALLAZGOS: Árbol traqueo-bronquial principal permeable. Mínima dilatación bronquiolar bilateral. Pulmones sin imágenes de condensación. No se identifica nódulos pulmonares sospechosos. Bandas parenquimatosas subpleurales de aspecto cicatricial en el segmento basal anteromedial del LII. Superficies pleurales y pericardio sin alteraciones. Corazón de tamaño normal. Calcificaciones coronarias. Grandes vasos mediastínicos de trayecto y calibre normales. Ateromatosis aórtica y de vasos supraaórticos. No se observa linfonodos mediastínicos aumentados de tamaño. Pequeño linfonodo calcificado hiliar derecho. Esqueleto torácico sin lesiones infiltrativas. Cambios de aspecto secuelar en el sexto arco costal posterior izquierdo. Nódulo hipodenso en el lóbulo tiroideo izquierdo de 16 mm. Pequeñas calcificaciones esplénicas, de aspecto granulomatoso. Disminución difusa de la densidad hepática.
IMPRESIÓN: Ateromatosis aórtica, coronaria y de vasos supraaórticos. Nódulo tiroideo izquierdo. Esteatosis hepática difusa.